TC DE TÓRAX
HALLAZGOS: Vía aérea principal permeable. No se observa focos de condensación. Bandas parenquimatosas en los lóbulos inferiores, que pueden ser de origen atelectásico o residual. Pequeño nódulo de 3 m de lóbulo superior izquierdo (imagen 42). No se observa nódulos pulmonares sospechosos ni derrame pleural. Nódulo calcificado en el lóbulo superior izquierdo, benigno. Grandes vasos mediastínicos de calibre conservado, con calcificaciones parietales en la aorta. Corazón de tamaño normal. Calcificaciones coronarias. Linfonodos mediastínicos de tamaño normal, algunos calcificados. Quistes hepáticos, el mayor de 52 mm en el lóbulo derecho.
IMPRESIÓN DIAGNÓSTICA: Ateromatosis aortocoronaria.